TC DE TÓRAX

DESCRIPCIÓN DE HALLAZGOS:
Tráquea y bronquios principales permeables. Atelectasia completa del lóbulo superior derecho, sin cambios. Clips quirúrgicos en hilio derecho. No se observa focos de condensación ni nódulos sospechosos. Bandas atelectásicas o cicatriciales subsegmentarias, sin cambios. Superficies pleurales y del pericardio sin alteraciones. Corazón de tamaño normal. Grandes vasos mediastínicos de calibre conservado. No se observan linfonodos mediastínicos mayores de 10 mm. En el esqueleto torácico no se observan lesiones destructivas. En la mama izquierda se observan nódulos calcificados de hasta 3 mm. Nódulo de 10 mm en la mama izquierda sin cambios significativos respecto a estudio previo.

IMPRESIÓN:
Control adenocarcinoma operado sin variaciones significativa respecto a estudio previo. Atelectasia completa del lóbulo superior derecho. Nódulo en la mama izquierda sin cambios.